Informe de TC de tórax

Descripción de hallazgos:
Árbol tráqueo bronquial principal permeable. Leve dilatación bronquial en los lóbulos inferiores. Pequeños granulomas calcificados bilaterales, benignos. No observo nódulos pulmonares de aspecto sospechoso. Superficie pleural y pericardio sin alteraciones. Corazón de tamaño normal. Calcificaciones en arterias coronarias. Grandes vasos mediastínicos de trayecto y calibre normal. El tronco de la arteria pulmonar mide 29 mm, sin embargo, las ramas principales derecha e izquierda están dilatadas. Placas de ateroma calcificadas parietales aórticas. Tejido con densidad partes blandas retrocrural derecho, de aproximadamente 53 x 20 mm, no presente en tomografía de abdomen del 24 de agosto de 2018. También se observa algunas imágenes nodulares con densidad partes blandas en relación a la superficie diafragmática derecha. No observo otros linfonodos mayores a 10 mm. Esqueleto torácico sin lesiones destructivas. Secuela de fractura de arcos costales anteriores izquierdos. Foco esclerótico en el segundo arco costal anterior izquierdo, compatible con foco de enostosis. Hidronefrosis derecha.

Impresión:
Tejido con densidad partes blandas retrocrural y diafragmático derecho, de aspecto neoplásico. Ateromatosis aortocoronaria. Dilatación de arterias pulmonares. Hidronefrosis derecha.